INFORME DE TC DE TÓRAX

HALLAZGOS:
Arbol traqueo-bronquial principal permeable. No hay imágenes de condensación ni derrame pleural. Pequeño nódulo pulmonar en el segmento basal lateral izquierdo de 3,2 mm. Fenómenos atelectásicos en lóbulo inferior izquierdo. Superficies pleurales y pericárdicas sin alteraciones. Corazón de tamaño normal. Grandes vasos mediastínicos de calibre y trayecto conservado. Aorta ascendente mide 32 mm, aorta descendente 29 mm y tronco de arteria pulmonar 21 mm. Linfonodos mediastínicos no aumentados de tamaño. Parénquima tiroideo sin alteraciones. Esqueleto óseo sin lesiones destructivas.

IMPRESIÓN:
Pequeño nódulo pulmonar en el lóbulo inferior izquierdo de naturaleza indeterminada.